Tomografía computada de tórax

Hallazgos:
Vía aérea central principal permeable. No se identifican focos de condensación ni nódulos mayores de 6mm. Opacidades atelectásicas en ambos lóbulos inferiores y bandas en lóbulo medio y língula. Derrame pleural bilateral leve, sin signos de loculación. Corazón de tamaño normal. Pericardio fino, sin derrame. Grandes vasos mediastínicos de calibre y trayecto conservado. Vía venosa central yugular derecha con extremo distal en vena cava superior. No identifico linfonodos mediastínicos aumentados de tamaño. Linfonodo axilar izquierdo calcificado. Esqueleto torácico sin lesiones agresivas evidentes. Sonda enteral de recorrido esofágico, con extremo distal infradiafragmático.

Impresión diagnóstica:
Derrame pleural bilateral leve y atelectasias basales.